Tomografía computada de tórax

Hallazgos:
Angiotac muy limitado por artefactos por movimiento respiratorio, hipoinsuflación pulmonar y por paso heterogéneo de contraste a través de ramas arteriales segmentarias y subsegmentarias.En estas condiciones, no se observan defectos de llene categóricos sugerentes de trombos en ramas principales.Tronco de la arteria pulmonar de 31 mm de diámetro. Corazón aumentado de tamaño, con relación VD/VI < a 1. No se observa derrame pericárdico. Ateromatosis coronaria. Derrame pleural bilateral, severo a derecha y con signos de loculación, y leve a moderado a izquierda, a ambos lados de mayor cuantía. Adenopatías axilares izquierdas de hasta 11 mm y paracardíaca derecha de 6 mm. Vía aérea principal permeable. Disminución del volumen pulmonar derecho, con similar atelectasia completa del lóbulo inferior, y atelectasia parcial de los lóbulos superior y medio, de discreta mayor cuantía. A izquierda se observa atelectasia parcial del lóbulo inferior, sin cambios. Opacidades de vidrio esmerilado y focos de relleno alveolar bilaterales de predominio a izquierda, con compromiso de todos los lóbulos. No se observan lesiones óseas de aspecto agresivo. Catéter del reservorio pectoral izquierdo y vía venosa central derecha con extremos distales en la vena cava superior. Daño hepático crónico, moderada ascitis, esplenomegalia y colaterales portosistémicas, sin variaciones. Cambios postgastrectomía parcial, sin cambios.

Impresión:
Examen técnicamente muy limitado, con paso heterogéneo de contraste a través de ramas segmentarias de la arteria pulmonar que impresiona corresponder a artefactos, sin poder descartar trombos en estos segmentos arteriales. Correlacionar con exámenes de laboratorio. Aumento del derrame pleural bilateral, severo a derecha y con signos de loculación; y leve a moderado a izquierda. Atelectasias completa del LID, sin cambios; parcial del LM y LID, de discreta mayor cuantía; y parcial del LII, sin variaciones. Compromiso pulmonar bilateral, con comparación limitada secundario a hipoventilación y artefacto de movimiento. Resto del estudio sin cambios significativos.